Informe de TC de tórax
Descripción de hallazgos: Vía aérea central principal permeable. No se identifican focos de condensación ni nódulos pulmonares sospechosos. Superficies pleurales y pericardio sin alteraciones. Grandes vasos mediastínicos de calibre y trayecto normales. Corazón de tamaño normal. No identifico linfonodos mediastínicos ni axilares aumentados de tamaño. Tejido tímico de aspecto habitual. Esqueleto torácico sin lesiones agresivas evidentes.
Impresión diagnóstica: Estudio torácico sin hallazgos patológicos significativos.